Informe de TC de tórax

Hallazgos:
Vía aérea principal permeable. No se observan focos de condensación ni nódulos sospechosos. No se identifica derrame pleural ni pericárdico. Corazón de tamaño normal. Grandes vasos mediastínicos permeables, de calibre normal. Adenopatía paracardíaca derecha de 7 mm. No se observan linfonodos mayores de 10 mm. No se observan lesiones óseas de aspecto agresivo.

Impresión diagnóstica:
Adenopatía paracardíaca derecha.